TC de tórax

Hallazgos:
Árbol traqueo-bronquial principal permeable. Pulmones adecuadamente insuflados, sin imágenes de condensación. Se han hecho visibles pequeños nódulos pulmonares (al menos seis) de alrededor de 3-4 mm, que no estaban presentes en el estudio anterior. El mayor de ellos se ubica en el segmento basal posterior del LII, mide 4 mm. Superficies pleurales y pericardio sin alteraciones. Corazón de tamaño normal. Grandes vasos mediastínicos de trayecto y calibre normales. No se observan linfonodos mediastínicos aumentados de tamaño. Esqueleto torácico sin alteraciones significativas.

Impresión:
Nódulos pulmonares de reciente aparición. Pueden corresponder a implantes neoplásicos secundarios.